TC de tórax

Hallazgos:
Examen técnicamente adecuado, con buena opacificación de la arteria pulmonar y sus ramas. No se observan defectos de llene en el árbol arterial pulmonar compatibles con trombos. Tronco de la arteria pulmonar de 24 mm de diámetro. Cámaras cardiacas de tamaño conservado, con relación VD/VI < 1. Grandes vasos mediastínicos sin alteraciones. El tejido adiposo del mediastino se observa aumentado de densidad, de límites imprecisos. Se observan algunos linfonodos superiores aumentados de tamaño, de límites mal definidos y otros de tamaño normal. Masa mal delimitada de densidad de partes blandas, que compromete la pared torácica anterior, los compartimientos cervicales IV y VI, los músculos pectorales, ambas regiones axilares, alcanzando el mediastino prevascular. Presenta pequeñas calcificaciones, áreas lobuladas de tejido adiposo y realce heterogéneo tras la administración de medio de contraste, no identificándose un claro plano de clivaje con la glándula tiroides, los músculos regionales, los vasos supraaórticos ni las venas yugulares internas, las cuales están obliteradas. La tráquea se observa parcialmente rodeada por esta lesión, desplazada a izquierda y disminuida de calibre en un 50% aproximadamente. En el mediastino está lesión sigue el trayecto de la región retroesternal desde el manubrio esternal hasta la región inferior del cuerpo esternal. Su mayor grosor y de 16 mm a este nivel. Adenopatías confluentes, con calcificaciones en las regiones axilares y retropectorales, también con imágenes con densidad adiposo en su espesor. En la región axilar derecha se observan adenopatías mejor delimitadas, de hasta 13 mm. Superficies pleurales y pericardio sin alteraciones. Árbol traqueo-bronquial principal permeable. Pulmones adecuadamente insuflados, sin imágenes de condensación ni nódulos. Bandas atelectásicas en ambos lóbulos inferiores y la língula. Cambios postquirúrgicos en ambas mamas. Esqueleto torácico sin lesiones de aspecto agresivo.

Impresión diagnóstica:
Lesión infiltrativa mal delimitada asociada a adenopatías calcificadas, que impresiona corresponder a una masa fibrosa, que compromete la región cervical inferior y el mediastino prevascular. Adenopatías mediastínicas y axilares. Examen negativo para tromboembolismo pulmonar.